TC de tórax

Antecedentes clínicos:
Sepsis sin foco.

Hallazgos:
Vía aérea permeable. Condensación en el segmento basal lateral y posterior del lóbulo inferior derecho y aumento atenuación en vidrio esmerilado en el resto los segmentos del lóbulo inferior. También se observa aumento de atenuación periférico en el segmento basal lateral del lóbulo inferior izquierdo. No se identifican nódulos sospechosos. Superficies pleurales normales. Aorta de trayecto y calibre normal. Corazón de tamaño normal. Linfonodos hiliares y mediastínicos sin alteraciones. Estructura ósea sin lesiones destructivas o infiltrativas.

Impresión:
Compatible con neumonía basal derecha. Aterosclerosis aórtica y coronaria.